Informe de TC de tórax
Hallazgos: Vía aérea principal permeable. No se observa focos de condensación. Persiste un tenue vidrio esmerilado peribroncovascular en el lóbulo superior derecho, que impresiona de aspecto residual; no han aparecido nuevas opacidades en vidrio esmerilado. Fino retículo subpleural bibasal, asociado a escasas bronquiolectasias por tracción, también sin cambios. No se observa nódulos sospechosos. Corazón y grandes vasos del mediastino de aspecto normal, sin cambios. No se observa derrame pleural ni pericárdico. Linfonodos mediastínicos de tamaño normal. Esqueleto torácico sin lesiones.
Impresión: Examen sin cambios significativos.